Tomografía computada de tórax

Hallazgos:
Tráquea y bronquios principales permeables. Pulmones adecuadamente insuflados. No se observa focos de condensación. Dos nódulos de 5 mm, redondeados en el lóbulo medio, el primero de ubicación parenquimatosa (Imagen 104) el segundo de ubicación subpleural (Imagen 115). Nódulo sólido de 4 mm en segmento posterior basal del lóbulo inferior derecho. Dos nódulos pulmonares izquierdos de 2 mm en el segmento apicoposterior del LS (imagen 61) y subpleural en basal lateral del lóbulo inferior (imagen 134). Pleura y pericardio normales. Corazón de tamaño normal. Grandes vasos mediastínicos de calibre y trayecto conservado. Extensa ateromatosis aortocoronaria y de troncos supraaórticos, destacando placa de superficie irregular en el arco aórtico. Linfonodos mediastínicos e hiliares de tamaño de aspecto normal. Esqueleto torácico sin lesiones infiltrativas ni traumáticas evidentes.

Impresión:
Nódulos pulmonares bilaterales de naturaleza indeterminada. Ateromatosis aortocoronaria y de troncos supraaórticos.